TC de tórax

Hallazgos:
Árbol traqueo-bronquial principal permeable. Gran artefacto por movimiento lo que dificulta la evaluación del parénquima pulmonar, en estas condiciones se aprecian los pulmones parcialmente insuflados, sin imágenes de condensación. Se aprecia opacidad difusa en vidrio esmerilado de predominio perihiiar y basal, asociado a engrosamiento septal y peribroncovascular y nódulos subpleurales bibasales. Superficies pleurales y pericardio sin alteraciones. Corazón de tamaño aumentado Grandes vasos mediastínicos de trayecto y calibre normales. En la aorta ascendente se aprecia defecto de llene irregular, que impresiona corresponder a una placa ateromatosa. Ateromatosis parietal calcica aortica. No se observan linfonodos mediastínicos aumentados de tamaño. Esqueleto torácico sin lesiones.

Impresión:
Defecto de llene de la aorta ascendente, que impresiona corresponder a una placa ateromatosa irregular. Ateromatosis calcica aortica. Corazón aumentado de tamaño. Signos sugerentes de edema pulmonar agudo.